Hallazgos:
No se observan imágenes de condensación ni nódulos sospechosos. Superficies pleurales y pericardio sin alteraciones. No se observa derrame. Corazón de tamaño normal. Grandes vasos mediastínicos de trayecto y calibre conservados. Mínima ateromatosis aorto-coronaria. No se observan linfonodos mediastínicos aumentados de tamaño. Fracturas desde el 3° hasta 7° arcos costales anteriores derechos, no desplazadas. No se observan otras lesiones óseas traumáticas ni destructivas en esqueleto torácico.

Impresión:
Fracturas costales derechas, no desplazadas. Mínima ateromatosis aorto-coronaria.